Tomografía computada de tórax
Descripción de hallazgos: Vía aérea central permeable. Engrosamiento parietal bronquial difuso. No se observan focos de condensación ni nódulos pulmonares. Leve enfisema pulmonar paraseptal. Superficies pleurales lisas. No se identifica derrame pleural ni neumotórax. Aumento de tamaño de las aurículas y aumento de grosor de la pared del VI. Sin derrame pericárdico. Marcapasos pectoral derecho con electrodo con extremo distal en pared lateral apical del ventrículo derecho. Tronco de la arteria pulmonar de 32 mm, con aumento de la relación de calibre arteria/bronquio segmentario > 1. Resto de los grandes vasos mediastínicos permeables, de trayecto y calibre normal. Ateromatosis aórtica y de vasos supraaórticos. Adenopatía paratraqueal inferior derecha de 17 mm. Nódulo tiroideo derecho de 9 mm parcialmente calcificado. Sin lesiones óseas de aspecto agresivo.
Impresión: Adenopatía paratraqueal inferior derecha. Dilatación de las aurículas. Dilatación del tronco pulmonar. Enfisema pulmonar. Ateromatosis aórtica y de vasos supraaórticos. Nódulo tiroideo derecho.